INFORME DE TC DE TÓRAX
DESCRIPCIÓN DE HALLAZGOS: Árbol traqueo-bronquial principal permeable. No se observa imágenes de condensación ni nódulos mayores de 5 mm. Corazón de tamaño normal. Calcificación en arterias coronarias. Pericardio sin alteraciones. Leve derrame pleural derecho. No se observa linfonodos mediastínicos mayores de 10 mm. Sonda enteral cursando por esófago con extremo distal infradiafragmático. Esqueleto torácico sin lesiones infiltrativas evidentes. Catéter yugular derecho con extremo distal en vena cava superior.
IMPRESIÓN: Leve derrame pleural derecho. Ateromatosis de arterias coronarias